Descripción de hallazgos:
Árbol traqueo-bronquial principal permeable. No observa focos de condensación ni nódulos sospechosos. Leve enfisema centrolobulillar y algunos quistes pulmonares, el mayor de ellas de hasta 23 mm en el segmento basal posterior del lóbulo inferior izquierdo. Opacidades reticulares periféricas asociadas a bronquiectasias y bronquiolectasias por tracción, de predominio hacia los lóbulos inferiores y áreas de panalización inicial. No se observa derrame pleural. Pericardio sin alteraciones. Corazón de tamaño normal. Ateromatosis aortocoronaria. Grandes vasos mediastínicos de trayecto y calibre conservados. Linfonodos paratraqueales inferiores e hiliares derechos de hasta 11 mm, parcialmente calcificados. Esqueleto torácico sin alteraciones infiltrativas ni expansivas.

Impresión:
Enfermedad intersticial difusa con fibrosis, con patrón compatible con UIP. Ateromatosis aortocoronaria.